TC DE TÓRAX

HALLAZGOS:
Árbol tráqueo-bronquial principal permeable. No se observan condensaciones. Enfisema centrolobulillar leve distribuido en lóbulos superiores. Imágenes quísticas bilaterales, mayor en lóbulo inferiores, que miden hasta 18mm, algunas peribroncovasculares a derecha, rodeadas de parénquima normal, algunos, con una fina pared. No se observan nódulos sospechosos. No se observa derrame pleural. Pericardio sin alteraciones. Grandes vasos de calibre conservado. Pequeñas placas calcificadas parietales en el arco aórtico. Corazón de tamaño normal. No se observan adenopatías mediastínicas. Acuñamiento vertebral de vértebra T12.

IMPRESIÓN:
Sin evidencias de diseminación de enfermedad de base en el tórax. Enfisema y pequeños quistes del espacio aéreo bilaterales. Acuñamiento vertebral dorsal. Ateromatosis aórtica.